TC DE TÓRAX
DESCRIPCIÓN DE HALLAZGOS: Árbol traqueo-bronquial principal permeable. No se observa imágenes de condensación. Imágenes en vidrio esmerilado bibasales, de aspecto ventilatorio. Algunos nódulos subpleurales bilaterales periféricos y pericisurales de hasta 9 mm. Pequeño nódulo de 2 mm en el segmento lateral del lóbulo medio. Leve enfisema centrolobulillar. Superficies pleurales y pericardio sin alteraciones. Corazón de tamaño normal. Asimetría de venas yugulares, con mayor calibre de la yugular interna derecha, inespecífico. Ateromatosis cálcica aórtica, de vasos supraaórticos y de arterias coronarias. No se observa linfonodos mediastínicos ni axilares aumentados de tamaño. Algunas calcificaciones de linfonodos hiliares izquierdos. Esqueleto torácico sin lesiones traumáticas ni infiltrativas evidentes. Hernia diafragmática posterior izquierda con contenido adiposo. Vesícula biliar sobredistendida, con cálculos en el lumen y engrosamiento parietal difuso, asociado a discreto edema perivesicular.
IMPRESIÓN: Nódulos pulmonares bilaterales de carácter indeterminado. Leve enfisema centrolobulillar. Ateromatosis cálcica aortocoronaria. Colelitiasis y cambios inflamatorios vesiculares.